TC DE TÓRAX

HALLAZGOS:
Tráquea y bronquios principales permeables. Se observan algunos linfonodos mediastínicos a nivel de la carina aproximadamente a 9 mm. Vaso del mediastino permeable de calibre normal. Corazón de tamaño conservado, sin derrame pericárdico. Los campos pulmonares se observan moderadamente expandidos, con imagen de condensación en el segmento basal posterior izquierdo y una atelectasia segmentaria en la base derecha. También destaca la presencia de un nódulo de aproximadamente 8 mm. en el segmento superior del inferior izquierdo. No se observa derrame pleural.